Descripción de hallazgos:
Se logra adecuado contraste a nivel de arteria pulmonar y sus ramas segmentarias. Defectos de llene endoluminal compatibles con trombos que comprometen ambas arterias pulmonares, interlobares y ramas segmentarias. Arteria pulmonar de aumentada de calibre, mide hasta 35 mm de diámetro máximo. La relación ventrículo derecho - ventrículo izquierdo es mayor a 1, con leve desviación del tabique interventricular hacia la izquierda y reflujo de contraste hacia las venas hepáticas. Aorta toráxica y troncos arteriales supra aórticos de calibre normales y permeables. Corazón de tamaño normal, sin derrame pericardico. Árbol tráqueo-bronquial principal de calibre normal y permeable. Pulmones bien insuflados. Opacidad con broncograma aereo de 22mm en el segmento lateral del lóbulo medio. Atelectasia subsegmentaria basal derecha. No hay derrame pleural ni neumotórax. No se observa linfonodos mediastínicos mayores a 10 mm.

Impresión diagnóstica:
Signos de tromboembolismo pulmonar masivo, con hipertensión pulmonar y sobrecarga ventricular derecha. Opacidad en el segmento lateral del lóbulo medio de naturaleza indeterminada.